TC de tórax

Descripción de hallazgos:
Árbol traqueo-bronquial principal permeable. No se identifican focos de condensación. En el segmento basal posterior del lóbulo inferior izquierdo se identifica el nódulo pulmonar sólido conocido, de contornos espiculados e irregulares, con broncograma aéreo y que muestra leve mayor tamaño respecto a control previo. Actualmente mide 18 x 13 mm en su eje axial mayor x 25mm en su eje cefalocaudal, con un volumen estimado por método semiautomático de 2,1 ml (antes de 17mm axial mayor y volumen de 18,1 ml). No se observa otros nódulos pulmonares mayores de 3 mm. Pequeñas opacidades nodulares adyacentes a las cisuras, con el aspecto de linfonodos intrapulmonares, sin cambios. Grandes vasos mediastínicos de calibre y trayecto conservados. Calcificaciones en el arco aórtico. Corazón de tamaño normal. No se observa derrame pericárdico. Superficies pleurales sin alteraciones. No se identifican linfonodos mediastínicos ni axilares mayores de 10 mm. Esqueleto torácico sin lesiones agresivas evidentes. Hemangioma en cuerpos vertebrales dorsales medios y lesión cistoídea en el aspecto posterior del 7º arco costal posterior izquierdo, de aspecto no agresivo y sin cambios. Cambios degenerativos en columna dorsal.

Impresión:
Nódulo pulmonar en lóbulo inferior izquierdo de aspecto sospechoso de neoplasia, de leve mayor tamaño respecto estudio de enero de 2019. Leve ateromatosis aórtica.